Tomografía computada de tórax
Hallazgos: Artefacto por movimiento respiratorio, mayor hacia las bases, que disminuye la calidad del examen. Vía aérea principal permeable. No se observa focos de condensación ni nódulos de morfología sospechosa. No se observa derrame pleural. Quiste aéreo de pared fina de 26 mm en el LSI, inespecífico. Grandes vasos mediastínicos permeables. Dilatación del tronco de la arteria pulmonar, mide 37 mm. Calcificaciones parietales aórticas. Corazón de tamaño conservado. Calcificación del anillo mitral. Leve cantidad de líquido pericárdico. Calcificaciones en arterias coronarias. No se observa adenopatías mediastínicas o hiliares. Esqueleto torácico sin lesiones infiltrativas. Secuela de fractura del 6to arco costal anterior derecho.
Impresión: Dilatación del tronco de la arteria pulmonar. Ateromatosis aortocoronaria. Leve derrame pericárdico.